Informe de TC de tórax

Hallazgos:
Adecuado contraste de arteria pulmonar y ramas principales. Defectos de llene compatibles con trombos en la arteria pulmonar derecha a nivel de su bifurcación, extendiéndose hacia las ramas anterior y rama segmentaria posterior del lóbulo superior derecho y a arteria interlobar, con compromiso de las ramas de los segmentos basales. A izquierda, comprometen la rama anterior del lóbulo superior y el origen de las ramas para los segmentos basales del lóbulo inferior, con extensión subsegmentaria. El tronco de la arteria pulmonar de calibre normal. Corazón de tamaño conservado, con una relación VD - VI menor a 1. Aorta torácica de calibre normal. Linfonodos mediastínicos de tamaño normal. Vía aérea principal permeable. No se observa imágenes de condensación. No se observa derrame pleural ni neumotórax. Pequeña hernia diafragmática posterior, con contenido adiposo.

Impresión:
Tromboembolismo pulmonar central bilateral sin signos de sobre carga ventricular derecha.